Hallazgos: Árbol tráqueo bronquial principal permeable con engrosamiento de su pared en forma difusa. Amputación de los vasos y bronquios del LSD por masa de hasta 9 cm x 7 cm de diámetro, ubicada preferentemente en el segmento anterior del LSD, de bordes espiculados que retrae la cisura mayor adyacente y se extiende hacia la pleura visceral, pleura mediastínica, el hilio ipsilateral y aparentemente a la pared del bronquio fuente izquierdo, la cual ha aumentado significativamente de tamaño respecto al estudio previo. Ha aparecido zona de engrosamiento intersticial en el LSD distribuida en forma difusa. Severo enfisema pulmonar centrolobulillar y paraseptal difuso. Nódulos sólidos pulmonares bilaterales, algunos calcificados, los cuales no han variado significativamente de tamaño, el de mayor tamaño en el segmento anterior del LSI de 15 mm de diámetro. Han aparecido pequeños nódulos pulmonares respecto a estudio previo. Opacidades lineales en ambos LS preferentemente hacia apical, de aspecto cicatricial, sin cambios significativos. No se observa derrame pleural. Adenopatías hiliares bilaterales, que han aumentado levemente de tamaño respecto a estudio previo. Grandes vasos mediastínicos de trayecto normal. Dilatación de la aorta ascendente, mide hasta 42 mm de diámetro. Placas ateromatosas, algunas calcificadas, en la aorta torácica, abdominal, coronarias y vasos supra-aórticos. Cambios degenerativos de la columna dorsal y fracturas antiguas de arcos costales posteriores derechos. Lesiones escleróticas en arcos costales izquierdos, de aspecto inespecífico.
Impresión diagnóstica: Masa pulmonar de aspecto neoplásico de LSD, de mayor tamaño respecto a estudio previo. Zona de engrosamiento intersticial periférico en LSD que pudiese corresponder a linfangitis carcinomatosa. Adenopatías hiliares bilaterales que han aumentado de tamaño respecto a estudio previo. Nódulos pulmonares sólidos bilaterales. Enfisema pulmonar, sin cambios. Atermatosis aórtica, coronaria y de vasos supra-aórticos.